Informe de TC de tórax
Descripción de hallazgos: Vía aérea principal permeable. No se observa focos de condenación. Bandas atelectásicas en el lóbulo inferior izquierdo. Imagen quística de 18 mm en la periferia del lóbulo inferior izquierdo, inespecífica. Persiste pequeño nódulo de 2 mm. subpleural lingular. No se observa nódulos mayores de 4 mm. No se observa derrame pleural. Grandes vasos mediastínicos de calibre y trayecto conservados. Corazón de tamaño normal. Linfonodos mediastínicos de tamaño normal.
Impresión: Examen sin variaciones respecto a estudio previo.